Tomografía computada de tórax
Hallazgos: Vía aérea principal permeable. Leve engrosamiento de las paredes bronquiales de la vía aérea periférica. No se observa focos de condensación ni nódulos pulmonares. Tampoco derrame pleural. Grandes vasos mediastínicos permeables y de calibre conservado. Placas de ateroma parcialmente calcificadas aórticas y en los troncos supraaórticos. Reservorio de quimioterapia en región pectoral superior derecha, con extremo de catéter en vena cava superior. Corazón de tamaño normal, no se identifica derrame pericárdico. No se observaron adenopatías. Cambios quirúrgicos de esófago - entero anastomosis en el mediastino inferior, no se observa masas adyacentes. Tampoco se identificaron lesiones óseas de carácter agresivo.
Impresión: Sin evidencias de diseminación torácica. Ateromatosis aórtica.